Informe de TC de tórax

Hallazgos:
Árbol traqueo-bronquial principal permeable. No se identifican imágenes de condensación ni nódulos sospechosos. Bandas atelectásicas en el lóbulo superior derecho. Superficies pleurales y pericardio sin alteraciones. Corazón de tamaño normal. Grandes vasos mediastínicos de trayecto y calibre normales. No se observa linfonodos mediastínicos aumentados de tamaño. Esqueleto torácico sin lesiones traumáticas ni infiltrativas evidentes. Pectus carinatum.

Impresión diagnóstica:
Sin hallazgos de significado patológico.